TC de tórax

Hallazgos:
Vía aérea principal permeable. No se observa focos de condensación ni nódulos pulmonares sospechosos. Nódulo calcificado en lóbulo superior izquierdo, benigno. Leve a moderado derrame pleural bilateral con densidad de agua, no loculado. Atelectasia parcial de los lóbulos inferiores. Grandes vasos mediastínicos permeables. Acentuada dilatación de la aorta ascendente y del arco proximal, la aorta ascendente alcanza un diámetro de 64 mm, presenta algunas placas de ateroma de superficie ulcerada parietales. La dilatación es algo asimétrica, lo que determina cierto plegamiento de la aorta tubular. Los restantes segmento de la aorta de calibre conservado. Troncos supraaórticos permeables. Corazón de tamaño normal. Leve cantidad líquido pericárdico. La aorta ascendente dilatada comprime la vena cava superior y la vena innominada, lo que se asocia a algunas colaterales venosas en el mediastino. Tronco arterial pulmonar de calibre normal. No se observaron adenopatías. Sin lesiones óseas de carácter agresivo. Acentuados cambios degenerativos vertebrales, con fusión de cuerpos cervicales inferiores.

Impresión:
Leve a moderado derrame pleural bilateral. Aneurisma de aorta ascendente y arco aórtico. Ateromatosis aórtica.